Tomografía computada de tórax
Hallazgos: Árbol traqueo-bronquial principal permeable. No se observan imágenes de condensación ni nódulos mayores de 5 mm. Dos pequeños nódulos de 4 mm, uno en vidrio esmerilado en segmento basal posterior y otro en el segmento basal lateral del lóbulo inferior izquierdo, inespecíficos. Atelectasia subsegmentaria del segmento apical del lóbulo superior derecho, asociada a pequeñas bronquiectasias por tracción. Superficies pleurales sin alteraciones. Pericardio sin derrame significativo. Distancia mínima del borde posterior del esternón al VD de 10 mm. Corazón de tamaño normal. Calcificaciones en vasos coronarios. Grandes vasos mediastínicos de trayecto y calibre normales. Aorta torácica de calibre normal en todos sus segmentos, con mínimas placas calcificadas en el cayado. En particular no se identifican placas calcificadas en aorta ascendente. El tronco de la arteria pulmonar mide 26 mm. Troncos supraaórticos de configuración habitual, de calibre conservado. No se observan linfonodos mediastínicos aumentados de tamaño. Algunos linfonodos parcialmente calcificados subcarinales e hiliares derechos. Linfonodo infra diafragmático de 10 mm cercano al hiato esofágico. Esqueleto torácico sin lesiones de aspecto agresivo. Ascenso de tejido adiposo a través del hiato esofágico.
Impresión diagnóstica: Mínima ateromatosis aórtica, no identificando placas en aorta ascendente. Enfermedad ateromatosa de vasos coronarios.